TC de tórax
Hallazgos: Árbol tráqueo-bronquial principal permeable, con secreciones que se movilizan parcialmente con la tos. Pulmones de volumen normal, con una alteración difusa, caracterizada por opacidades reticulares finas de predominio periférico y basal, aumento de atenuación en vidrio esmerilado que predomina en las zonas de retículo y bronquioloectasias por tracción. No se observan focos de panalización, condensación o signos de atrapameinto aéreo. Opacidades nodulares mal definidas en ambos lóbulos superiores de hasta 10 mm. Nódulo calcificado de 8 mm en segmento basal anterior del LID. No se observa derrame pleural. Grandes vasos mediastínicos de trayecto y calibre normal. Ateromatosis cálcica de aorta y coronarias. Linfonodos mediastínicos aumentado de tamaño (grupo 4L y 5), supraclaviculares izquierdos (grupo 1) e hiliares izquierdos (grupo 10). Corazón de tamaño normal. Nódulos tiroídeos de contenido hipodenso de hasta 6 mm, de pared calcificada a derecha. No se observan lesiones óseas destructivas. Esófago con contenido en su interior, sin engrosamientos parietales.
Impresión diagnóstica: Adenopatías hiliares y mediastínicas compatibles con implantes secundarios. Signos de enfermedad pulmonar difusa con elementos de fibrosis, con patrón de posible UIP. Ateromatosis cálcica de aorta y coronarias. Pequeños nódulos pulmonares de naturaleza indeterminada. Nódulos tiroídeos bilaterales.